Tomografía computada de tórax

Hallazgos:
Vía aérea principal permeable. Pulmones adecuadamente insuflados, no se observan focos de condensación. Los pequeños nódulos que se controlan, en segmento apicoposterior de lóbulo superior izquierdo, anteromedial del lóbulo inferior izquierdo y segmento posterior del lóbulo superior derecho, no presentan cambios, midiendo hasta 4 mm (imágenes 124, 197 y 101 respectivamente). No han aparecido nuevos nódulos. No se observa derrame pleural. Pericardio sin alteraciones. Corazón de tamaño normal. Grandes vasos mediastínicos de trayecto y calibre normal. No se observa linfonodos mediastínicos ni axilares aumentado de tamaño. Pequeños linfonodos retrocrurales derechos de hasta 6 mm, que no han variado de tamaño. Prótesis humeral izquierda. Esqueleto torácico sin lesiones destructivas evidentes.

Impresión:
Estabilidad de nódulos pulmonares que se controlan.